TOMOGRAFÍA COMPUTADA DE TÓRAX

HALLAZGOS:
Tráquea y bronquios principales permeables. En el parénquima pulmonar se ven varias lesiones pulmonares, un nódulo sólido polilobulado de 8,5 mm en el segmento anterior del lóbulo superior derecho (imagen 70) y nódulos cavitados, uno de 12 mm en el segmento apical del lóbulo superior derecho (imagen 61), y uno de 14 mm en el segmento basal posterior del lóbulo inferior derecho. No observo signos de linfangitis. Corazón y vasos del mediastino de calibre y trayecto normal, no hay adenopatías mediastínicas hiliares ni supraclaviculares. No se demostró lesiones óseas sospechosas. No hay derrame pleural ni pericárdico. Reservorio de quimioterapia en pared torácica superior izquierda con extremo distal de catéter en vena cava superior.

IMPRESIÓN:
Nódulos pulmonares, dos de ellos cavitados compatibles con implantes secundarios.